Informe de TC de tórax

Hallazgos:
Tráquea y bronquios principales permeables. Mínimo enfisema paraseptal en el lóbulo superior derecho. Algunos tenues micronódulos en vidrio esmerilado en disposición centrolobulillar en lóbulos superiores, inespecíficos, posiblemente en relación con hábito tabáquico. Nódulo en vidrio esmerilado de 8 mm en el segmento medial del lóbulo medio (imagen 149). Nódulo sólido subpleural de 5 mm en el lóbulo inferior izquierdo, de aspecto no agresivo. No se observa condensaciones ni derrame pleural. Grandes vasos mediastínicos de calibre y trayecto conservado. Placas de ateroma parcialmente calcificadas parietales aórticas. Linfonodos subaórtico de 11 mm. No se observa otros linfonodos mayores de 10 mm. Estructuras óseas visibles sin alteraciones. Tiroides presenta nódulo heterogéneo, hipodenso, en el lóbulo izquierdo de 15 mm.

Impresión:
Nódulo en vidrio esmerilado del LM, de naturaleza indeterminada, que se sugiere controlar en 6 a 12 meses. Leve enfisema pulmonar. Adenopatía subaórtica, inespecífica. Nódulo tiroideo izquierdo. Ateromatosis aórtica.